Tomografía computada de tórax
Descripción de hallazgos: Vía aérea principal permeable. No se observa focos de condensación ni nódulos pulmonares de carácter sospechoso. Atelectasias subsegmentarias bibasales. Grandes vasos mediastínicos permeables y de calibre conservado. Corazón de tamaño normal, no se observa derrame pericárdico. Adenopatía paracardíaca derecha, de 8 mm.- Superficie pleural lisa, sin derrame. Esqueleto torácico sin lesiones de carácter agresivo. Presencia de tejido tímico en mediastino anterior, posiblemente por hiperplasia.
Impresión: Pequeña adenopatía paracardíaca derecha, inespecífica.